TC de tórax
Descripción de hallazgos: Árbol traqueo-bronquial principal permeable. Pequeño tapón de impactación mucosa distal en LM. Pulmones adecuadamente insuflados, sin imágenes de condensación. Pequeños nódulos intracisurales izquierdos de hasta 4 mm, con el aspecto de linfonodos intracisurales. Superficies pleurales y pericardio sin alteraciones. Corazón de tamaño normal. Grandes vasos mediastínicos de trayecto y calibre normales. No se observan linfonodos mediastínicos aumentados de tamaño. Esqueleto torácico sin lesiones traumáticas ni infiltrativas evidentes. Pequeño nódulo tiroideo derecho de 5mm, sin cambios.
Impresión: Examen sin cambios al comparar con estudio previo. Pequeño nódulo tiroideo derecho.